Hallazgos: Artefacto de movimiento hacia las bases, lo que limita la interpretación a este nivel. Adecuada opacificación de la arteria pulmonar y sus ramas. No se observan defectos de llene en el árbol arterial pulmonar compatibles con trombos. Tronco de la arteria pulmonar de 20 mm de diámetro, normal. Cámaras cardiacas de tamaño conservado, con relación VD/VI < 1. Aorta de calibre normal. Superficies pleurales y pericardio sin alteraciones. Linfonodos mediastínicos aumentados de tamaño. Árbol traqueo-bronquial principal permeable. No se observan imágenes de condensación ni nódulos sospechosos. Opacidades de atenuación en vidrio esmerilado parcheadas en lóbulo inferior derecho. Esqueleto torácico sin lesiones traumáticas ni infiltrativas evidentes. Pequeña hernia hiatal por deslizamiento. Glándula tiroides de menor tamaño que lo habitual. Pequeño nódulo en mama derecha de 12 mm.
Impresión: Examen sin evidencias de tromboembolismo pulmonar. Leve vidrio esmerilado basal derecho, que puede estar en el contexto de patología inflamatoria. Pequeño nódulo de mama derecha.